Hallazgos: Examen técnicamente adecuado, con buena opacificación de la arteria pulmonar y sus ramas. No se observan defectos de llene en el árbol arterial pulmonar compatibles con trombos. Tronco de la arteria pulmonar d3 31 mm de diámetro. Cardiomegalia, con relación VD/VI < 1. Ateromatosis aortica, sin estenosis significativas. No se observan linfonodos mediastínicos aumentados de tamaño. Superficies pleurales y pericardio sin alteraciones. Árbol traqueo-bronquial principal permeable. Aumento de la densidad en vidrio esmerilado bilateral, que puede estar en contexto de hipoinsuflación. Nódulos calcificados apical derecho de 3 mm, en el segmento superior del LID de 3 mm, en l segmento ántero-medial del LII de 4 mm. Espondilosis dorsal Nódulo suprarenal izquierdo de 10 mm y 33 UH, de naturalzeza indeterminada.
Impresión: Examen sin evidencias de tromboembolismo pulmonar Signos de hipertension pulmonar. Nódulos pulmonares de naturaleza benigna Nódulo suprarenal izquierdo de naturaleza indeterminada. Cardiomegalia. Ateromatosis aortica.